INFORME DE TC DE TÓRAX
HALLAZGOS: Enfisema centro lobulillar mayor en las regiones superiores de ambos pulmones. Bandas lineales atelectásicas basales. En ambos pulmones se observan múltiples opacidades nodulares y pequeños nódulos con diámetros menores de 7 mm cuyas formas varían, algunos de los cuales se aprecian como nódulos bien definidos, otros parcialmente delimitados y otros como opacidades en vidrio esmerilado. Su distribución es aleatoria y predominan en las regiones medias y superiores. Estos nódulos estaban presentes en examen previo, y aunque ambos exámenes son parcialmente comparables, no observo importantes variaciones. En las regiones inferiores, prácticamente no se observan nódulos. Tráquea y bronquios principales permeables, con engrosamiento de pared bronquiales, los sugieren cambios inflamatorios. Grandes vasos de configuración y calibre normal. Corazón de tamaño normal. Leve engrosamiento pericárdico. No se observan linfonodos hiliares o mediastínicos aumentados de tamaño. Catéter de quimioterapia con extremo en vena cava superior.
IMPRESIÓN: Nódulos y opacidades nodulares en el parénquima pulmonar de aspecto indeterminado sin cambios importantes al comparar con examen anterior. Se sugiere controlar. Enfisema pulmonar.